TC DE TÓRAX

DESCRIPCIÓN DE HALLAZGOS:
Vía aérea principal permeable. No se observa focos de condensación. Bandas atelectásicas bibasales. Nódulo pulmonar sólido de 5 mm en el segmento superior del lóbulo inferior izquierdo, sin cambios (imagen 141). Muy tenue opacidad nodular en vidrio esmerilado de 7 mm en el segmento apical del lóbulo superior derecho (imagen 98), no visible en examen previo. Imágenes aisladas enfisema centrolobulillar. No se observa derrame pleural, pequeña calcificación pleural basal izquierda, inespecífica. Grandes vasos mediastínicos permeables, placas de ateroma parcialmente calcificadas aórticas. Corazón aumentado de tamaño, no se observa derrame pericárdico. Linfonodos mediastínicos de tamaño normal. Nódulos tiroideos izquierdos hipodensos de hasta 13 mm. Esqueleto torácico sin lesiones traumáticas o infiltrativas.

IMPRESIÓN DIAGNÓSTICA:
Pequeño nódulo del lóbulo inferior izquierdo, estable. Aparición de pequeño nódulo subsólido en el lóbulo superior derecho, inespecífico. Ateromatosis aórtica. Cardiomegalia. Nódulos tiroideos izquierdos.